Informe de TC de tórax
Hallazgos: Tráquea y bronquios principales permeables. No se observa focos de condensación. Nódulo ovalado retráctil subpleural del segmento superior del LID, parcialmente calcificado, de 30 mm, tercera atelectasias subsegmentarias del lóbulo, de aspecto secuelar. Nódulo de 5 mm en el segmento apical del LSD (imagen 90). Dos nódulos de hasta 4 mm en segmento medial del LM (imagen 142 y 147). Nódulo de 3 mm en el segmento superior del LID (imagen 128). Nódulo pulmonar de 5 mm basal anteromedial izquierdo (imagen 215) y nódulo de 3 mm en el segmento superior del lóbulo inferior izquierdo (imagen 159). Superficies pleurales lisas. Derrame pleural laminar derecho. Corazón de tamaño normal. Grandes vasos del mediastino de calibre normal, permeables. Algunos linfonodos en cadenas mamarias internas y paracardíacos derechos de hasta 7 mm. Esqueleto torácico sin lesiones traumáticas ni destructivas. Signos de daño hepático crónico con voluminosas lesiones hipervasculares multifocales de hasta 90 mm y leve ascitis perihepática y periesplénica, concordantes con el diagnóstico de referencia. Esplenomegalia.
Impresión: Nódulos pulmonares bilaterales de naturaleza indeterminada. Pequeñas adenopatías mediastínicas. Derrame pleural laminar derecho.